Informe de TC de tórax

Descripción de hallazgos:
Examen limitado por artefacto de movimiento respiratorio y adquisición en espiración. Árbol traqueo-bronquial principal permeable. Ascenso diafragmático derecho. Engrosamiento septal y del intersticio axial bilateral, asociado a imágenes en vidrio esmerilado y pequeños focos de relleno alveolar de distribución en parche y predominio en lóbulos superiores, que impresionan de mayor cuantía que en examen previo. Derrame pleural bilateral leve a moderado, que impresiona de mayor cuantía que en examen previo, asociado a atelectasia parcial de los lóbulos inferiores, Corazón de tamaño conservado. No se observa derrame pericardico. Grandes vasos mediastínicos de trayecto y calibre normales. No se observan linfonodos mediastínicos aumentados de tamaño. Linfonodos cervicales inferiores y axilares de hasta 25 mm en la región axilar derecha, sin cambios significativos respecto a examen previo. Esqueleto torácico sin lesiones destructivas. Bocio tiroideo, con nódulo hipodenso de 6 mm en el lóbulo derecho. Catéter subclavio derecho son su extremo distal en vena cava superior. Sonda enteral con su extremo distal en abdomen.

Impresión:
Hallazgos compatibles con edema pulmonar. Derrame pleural bilateral de leve mayor cuantía que en TC previa. Atelectasia parcial de lóbulos inferiores. Bocio nodular.